TC de tórax

Descripción de hallazgos:
Árbol traqueo-bronquial permeable. Parénquima pulmonar sin imágenes de condensación ni nódulos mayores a 3 mm. Opacidades en vidrio esmerilado en los segmentos posteriores bilaterales y bandas atelectasicas bibasales, que a izquierda se asocian a elevación del hemidiafragma izquierdo. Corazón de tamaño normal. No se observa derrame pericardico. Grandes vasos mediastínicos de trayecto y calibre normal normales. Calcificaciones parietales de aorta y sus ramas supraaorticas. No se observan linfonodos mediastínicos aumentados de tamaño. Linfonodo paracardíaco de 8 mm. Dudoso engrosamiento parietal de la unión gastroesofágica que debe estar dado por varices a este nivel. Derrame pleural laminar izquierdo. Esqueleto torácico sin lesiones de destructivas.

Impresión diagnóstica:
Opacidades y bandas atelectásicas bibasales. Adenopatía paracardiaca. Ateromatosis calcificada aortocoronaria.